Hallazgos: Árbol traqueo bronquial principal permeable. No se observa imágenes de condensación ni nódulos sospechosos. Nódulos calcificados, benignos, en el segmento anterior y apical del lóbulo superior derecho. Superficies pleurales y pericardio sin alteraciones. Corazón de tamaño normal. Grandes vasos mediastínicos de trayecto y calibre normales. No se observa linfonodos mediastínicos aumentados de tamaño. Esqueleto torácico sin lesiones traumáticas ni destructivas. Nódulo tiroideo izquierdo de 4 mm, sin cambios.
Impresión: Examen sin evidencia de metástasis en el tórax.